TOMOGRAFÍA COMPUTADA DE TÓRAX
ANTECEDENTES: Estudio enfermedad autoinmune.
DESCRIPCIÓN DE HALLAZGOS: Árbol traqueobronquial principal permeable. No se identifican focos de condensación. Nódulo pulmonar sólido adyacente a la cisura izquierda de 8 mm (volumetría estimado por método semiautomático 0,23 ml). Bandas atelectásicas en lóbulo medio y base pulmonar izquierda. Superficies pleurales y pericardio sin alteraciones. Corazón de tamaño normal. Grandes vasos mediastínicos de calibre y trayecto conservado. No identifico adenopatías mediastínicas ni axilares. Esqueleto torácico sin lesiones agresivas evidentes.
IMPRESIÓN DIAGNÓSTICA: Nódulo pulmonar izquierdo incidental, indeterminado. Considerar controlar entre 6 a 12 meses de estimarse necesario.